Hallazgos:
Árbol traqueo-bronquial principal permeable. Escasas secreciones en tráquea. Opacidades en vidrio esmerilado periféricas en el segmento superior del lóbulo inferior izquierdo y otra más pequeña en el segmento basal lateral del lóbulo inferior derecho. Se identifican 2 nódulos poligonales de 5 mm en el segmento lateral del lóbulo medio, que por su morfología y ubicación podrían corresponder a linfonodos. No se observa nódulos de carácter sospechoso. Superficies pleurales y pericardio sin alteraciones. Corazón de tamaño normal. Grandes vasos mediastínicos de trayecto y calibre normales. Ateromatosis aórtica, coronaria y de troncos supraaórticos. No se observan linfonodos aumentados de tamaño. Esqueleto torácico sin lesiones agresivas.

Impresión:
Pequeñas opacidades en vidrio esmerilado periféricas en lóbulos inferiores, mayor a izquierda, de aspecto inflamatorio - infeccioso. Ateromatosis aórtica, coronaria y de troncos supraaórticos.